Tomografía computada de tórax
Descripción de hallazgos: Árbol tráqueo-bronquial principal permeable. Grandes vasos mediastínicos de trayecto y calibre normal. Calcificaciones aórticas parietales. Pulmones bien insuflados, sin imágenes de condensación. Nódulo en segmento lateral del lóbulo medio de 3 mm, sin cambios. Nódulo en segmento posterior de LSD de 2 mm, sin cambios. Enfisema centrolobulillar y paraseptal de predominio en lóbulos superiores. No se observa derrame pleural. No se observa linfonodos mediastínicos aumentados de tamaño. Corazón de tamaño normal.
Impresión: Nódulos pulmonares de naturaleza indeterminada, sin cambios respecto a examen previo de 05/10/2011. Enfisema pulmonar.